Descripción de hallazgos: Árbol traqueobronquial principal permeable. Pequeñas opacidades centrolobulillares y de relleno alveolar agrupadas en el segmento posterior del lóbulo superior derecho. Han disminuido las atelectasias basales, persistiendo algunas atelectasias segmentarias. Bandas atelectásicas en la língula. No se observa nódulos mayores de 5 mm. No se observa derrame pleural ni engrosamientos pleurales. Aorta torácica y el tronco de la arteria pulmonar son de calibre normal. Menor calibre de la vena yugular interna derecha y de la vena innominada, asociado a desarrollo de circulación colateral venosa en pared torácica, compatible con trombosis crónica. Ateromatosis cálcica y no cálcica aórtica y de arterias coronarias. Corazón de tamaño normal, sin derrame pericárdico. Calcificaciones en válvula mitral y velos valvulares aórticos. No se observa linfonodos en mediastino que midan más de 10 mm. No han aparecido lesiones óseas de aspecto agresivo. Reservorio de quimioterapia en hemitórax derecho con catéter venoso central en vena cava superior.
Impresión: Sin evidencia de diseminación secundaria de primario conocido. Aparición de opacidades centrolobulillares y de relleno alveolar en LSD, de probable origen inflamatorio. Disminución de las atelectasias basales. Resto del estudio sin cambios.